INFORME DE TC DE TÓRAX

DESCRIPCIÓN DE HALLAZGOS:
Aneurisma de la aorta torácica a nivel de la raíz con diámetro máximo de 50 x 49 mm y en su porción ascendente, con diámetro máximo de 52 x 48 mm, sin signos sugerentes de complicación actual. Resto de los segmentos de la aorta de calibre normal. No se observa placas de ateroma. Tronco de la arteria pulmonar de 21 mm de diámetro. Corazón de tamaño normal. Linfonodos mediastínicos de tamaño normal. Superficies pleurales y pericardio sin alteraciones. Árbol traqueo-bronquial principal permeable. Pulmones adecuadamente insuflados, sin imágenes de condensación ni nódulos mayores de 4 mm. Nódulo calcificado de 3 mm en lóbulo inferior izquierdo, benigno. Esqueleto torácico sin lesiones traumáticas ni destructivas evidentes.

IMPRESIÓN DIAGNÓSTICA:
Aneurisma de la raíz y aorta ascendente, sin signos de complicación actual.